Informe de TC de tórax
Hallazgos: Vía aérea principal permeable. No se observan imágenes de condensación. Nódulo calcificado de 2 mm basal posterior derecho (imagen 121), benigno. No se identifican nódulos sospechosos. Pequeñas bandas atelectásicas basales bilaterales. No se identifica derrame pleural ni pericárdico. Corazón de tamaño normal. La pared libre del VD se encuentra a 6 mm de el cuerpo esternal Ateromatosis cálcica de los 3 vasos coronarios principales. Grandes vasos mediastínicos de calibre normal. El tronco de la arteria pulmonar mide 21 mm. Ateromatosis aórtica y de vasos supraaórticos. Calcificaciones parietales aórticas en el cayado y aorta descendente. En la aorta ascendente no se observan placas de calcio. No se observan linfonodos mediastínicos ni axilares aumentados de tamaño. Esqueleto torácico sin lesiones infiltrativas ni traumáticas evidentes
Impresión: Enfermedad ateromatosa coronaria de 3 vasos. Ateromatosis aórtica y de vasos supraaórticos.